TOMOGRAFÍA COMPUTADA DE TÓRAX
DESCRIPCIÓN DE HALLAZGOS: Examen limitado por ausencia de uso de medio de contraste. Árbol traqueobronquial principal permeable. Engrosamiento concéntrico de la tráquea y bronquios principales. Area de obliteración del bronquio fuente derecho Atelectasia completa del pulmón derecho secundaria a masivo derrame pleural ipsilateral, sin signos de loculación. No se observa derrame pleural izquierda. Pulmón izquierdo parcialmente expandido, presentar bandas atelectásicas de predominio basal. Placas calcificadas pleurales bilaterales. Corazón de tamaño normal. No se observa derrame pericárdico. Aumento del diámetro del tronco de la arteria pulmonar, mide hasta 21 mm. Aorta de trayecto y calibre conservado, con múltiples placas ateromatosas calcificadas. Troncos supraaórticos de trayecto y calibre conservado. No se observan informado mediastínicos mayores de 10 mm de diámetro menor. Esqueleto torácico sin lesiones traumáticas ni destructivas evidentes. Hígado disminuido de tamaño, con múltiples lobulaciones. Vesícula biliar parcialmente distendida con múltiples litiasis en su interior. Bazo aumentado de tamaño mide hasta 131 mm. Moderada hidroureteronefrosis derecha.
IMPRESIÓN: Severo derrame pleural derecho. Segmento obliterado del bronquio fuente derecho que se sugiere caracterizar con estudio contrastado o eventual estudio endoscopico Placas pleurales calcificadas bilaterales. Considerar exposición a asbesto. Aumento del diámetro del tronco arterial pulmonar, que puede ser secundario a hipertensión pulmonar. Ateromatosis aórtica. Signos de daño hepático crónico asociado a esplenomegalia. Colelitiasis Hidroureteronefrosis derecha.